TC de tórax

Hallazgos:
Vía aérea principal permeable, con algunas secreciones mucosas. Marcado ascenso del hemidiafragma izquierdo. Retículo y engrosamiento septal liso interlobulillar de predominio subpleural y distribución heterogénea, con gradiente ápico-basal, asociado bronquiectasias-bronquiolectasias por tracción, tenue vidrio esmerilado en las zonas descritas y algunos focos de panal bibasales. No se observa focos de condensación ni nódulos pulmonares mayores de 6 mm. El Lobulillo de atrapamiento aéreo en el segmento medial del lóbulo medio. Superficies pleurales y pericardio sin alteraciones. Corazón de tamaño normal. Grandes vasos mediastínicos de trayecto y calibre normales. Ateromatosis calcificada aorto-coronaria y de troncos supraaórticos. No se observa linfonodos mediastínicos aumentados de tamaño. Esqueleto torácico sin lesiones infiltrativas. Múltiples hemangiomas en los cuerpos vertebrales dorsales.

Impresión:
Enfermedad pulmonar difusa con elementos de fibrosis y patrón consistente con UIP. Ateromatosis aorto-coronaria calcificada.